TC de tórax

Hallazgos:
Árbol tráqueo bronquial principal permeables, con escasas secreciones traqueales. Condensación en el segmento apical del lóbulo superior derecho, de disposición peribroncovascular que respeta la periferia. También opacidades en vidrio esmerilado también de disposición peribroncovascular del lóbulo medio y otros pequeños focos parcheados en vidrio esmerilado en ambos lóbulos inferiores y superior izquierdo. Derrame pleural leve bilateral, mayor a derecha. Atelectasias de aspecto pasivo bilaterales, mayor a derecha. Nódulo sólido de 7 mm en el segmento apico posterior del lóbulo superior izquierdo (imagen 61). No se observan otros nódulos mayores de 4 mm. Corazón de tamaño normal. Pericardio sin alteraciones. Calibre del tronco de la arteria pulmonar normal, mide 27 mm. Grandes vasos mediastínicos de trayecto y calibre conservado. Adenopatías paratraqueales superiores e inferiores derechas, la mayor de ellas de 15 mm. Esqueleto torácico sin lesiones traumáticas ni infiltrativas evidentes. Catéter venoso yugular izquierdo con extremo distal insinuado en auricula derecha

Impresión diagnóstica:
Neumonia multifocal bilateral. Derrame pleural bilateral leve. Adenopatias mediastínicas. Pequeño nódulo pulmonar izquierdo de naturaleza indeterminada.